Informe de TC de tórax
Descripción de hallazgos: Aorta torácica de calibre normal, levemente elongada, con pequeñas placas de ateroma parcialmente calcificada las paredes. No se identifican hematoma murales, flap de disección ni placas ulceradas. Las medidas de la aorta sus siguientes. Raíz aórtica 24 x 18 mm. Seno de Valsalva 33 x 33 x 32 mm. Unión sino tubular 28 x 30 mm. Aorta tubular ascendente 32 x 29 mm Aorta ascendente distal 27 x 26 mm Cayado aórtico 24 x 24 mm. Aorta descendente proximal 21 x 22 mm. Aorta descendente distal supradiafragmática 19 x 20 mm. Tronco vasculares supraaórticos elongados, de calibre normales, con leve ateromatosis cálcica en arteria subclavia izquierda no obstructiva. Cambios postquirúrgicos de cirugía de revascularización miocárdica. Puente de LIMA a la DA y puente aortocoronario derecho, permeables. Electrodos epipericárdicos abandonados. Corazón de tamaño normal, con leve hipertrofia del septo basal de 12 mm. Hipodensidad subendocárdico en ápex anteroseptal, que puede corresponder a pequeña cicatriz infarto. No se observa derrame pericárdico. Arteria pulmonar de 20 mm, permeables. Tráquea y bronquios permeables. Bronquiectasias para segmento todo de anterior del lóbulo superior derecho asociado mosaico de perfusión. Quiste pulmonar aislado en língula de 5 mm. Banda atelectásica subsegmentaria lingular. No se identifican áreas de condensación. Discreto retículo fino periférico basal bilateral, mayor a derecha. Pequeño área fibrosis focal en lóbulo inferior izquierdo asociado a osteofito. No se observa derrame pleural. No se identifican adenopatías. Pequeña hernia de hiato por deslizamiento. Cambios degenerativo de la columna dorsal. No se identifican lesiones óseas destructivas. Cerclajes esternales continuos.
Impresión diagnóstica: Ateromatosis aortocoronaria. Cambios postquirúrgicos de cirugía revascularización miocárdica, con puentes arteriales permeables. Pequeña cicatriz de infarto subendocárdico anteroseptal del VI. Bronquiectasias en segmento del lóbulo superior derecho con signos de constricción focal. Pequeña hernia hiatal.